Descripción de hallazgos: Tráquea y bronquios principales permeables, con secreciones mucosas traqueales e impactaciones mucosas en segmento medial del LM, con atelectasia parcial de éste. Divertículo traqueal. Condensación del segmento lateral del lóbulo medio Retículo intralobulillar subpleural de predominio basal asociado a bronquielectasias por tracción. No se observa panal como rasgo predominante. Engrosamiento septal liso y del intersticio axial bilateral, con patrón en mosaico con presencia de vidrio esmerilado parcheado de predominio perihiliar. No se observa nódulos sospechosos. Derrame pleural moderado derecho y leve izquierdo. Cardiomegalia con dilatación de ambas aurículas. Pericardio sin alteraciones. Grandes vasos mediastínicos de trayecto y calibre normal. Calcificación parietal de aorta ascendente, descendente, arco, coronarias y vasos supraaórticos. Adenopatías retrotraqueales, prevasculares, paratraqueal inferior izquierda y subcarinales de hasta 13 mm. Secuelas de fracturas costales izquierdas. No se observa lesiones infiltrativas.
Impresión diagnóstica: Signos de enfermedad pulmonar difusa con fibrosis, con elementos de congestión pulmonar sobreagregada. Derrame pleural bilateral, mayor a derecha. Cardiomegalia. Condensación y atelectasia del LM. Ateromatosis aorto-coronaria y de vasos supraaórticos. Adenopatías mediastínicas.